INFORME DE TC DE TÓRAX

HALLAZGOS:
Tráquea y bronquios permeables, de calibre normal. Parénquima pulmonar de estructura conservada, sin focos de condensación ni nódulos mayores de 3 mm. Superficies pleurales normales, sin derrame. Grandes vasos mediastínicos de trayecto y calibre conservado. Corazón de tamaño normal. Pericardio sin alteraciones. Linfonodos hiliares y mediastínicos de tamaño normal. No se identifican lesiones óseas destructivas. Leve aumento de partes blandas adyacente a la articulación costo vertebral de T12 a derecha.

IMPRESIÓN:
Leve aumento de partes blandas paraespinal inferior derecho. No se observan otros hallazgos.